TC de tórax
Descripción de hallazgos: Tronco de la arteria pulmonar adecuadamente contrastado y permeable, mide aproximadamente 23 mm. No se observan defectos de llene sugerentes de trombos en sus ramas principales ni segmentarias. Corazón de tamaño normal. No se observan trombos intracavitarios. Se observa 2 nódulos pulmonares mixtos (componente sólido y en vidrio esmerilado), uno de 12 mm en el segmento posterior del lóbulo superior derecho y otro de 9 mm en el segmento anterior del lóbulo superior izquierdo. Árbol traqueobronquial principal permeable y de calibre normal. Grandes vasos mediastínicos de calibre normal. No se observan linfonodos mediastínicos aumentados de tamaño.
Impresión: Examen negativo para TEP. Nódulos pulmonares mixtos. Se sugiere control precoz (uno o dos meses). Si estos persisten, deben considerarse nódulos sospechosos de malignidad.